TC DE TÓRAX
HALLAZGOS: Árbol tráqueo-bronquial principal permeable. Leve disminución de calibre de bronquios segmentarios del lóbulo inferior izquierdo. Condensación y atelectasia parcial del lóbulo inferior izquierdo. Pequeño foco de relleno alveolar en língula. Bandas atelectásicas en el lóbulo medio y lóbulo inferior derecho, con algunos fenómenos de retracción. No se observa derrame pleural. Grandes vasos mediastínicos de trayecto y calibre normales. Corazón de tamaño normal. Algunos linfonodos mediastínicos menores de 10 mm. Linfonodos hiliares izquierdos de hasta 7 mm parcialmente calcificados. Tiroides levemente aumentada de tamaño con algunos nódulos hipodensos de hasta 10 mm. Pequeña hernia diafragmática posterior derecha con contenido adiposo. Cuerpo óseo corticado de 6 mm adyacente a la apófisis espinosa de T1. Imágenes focales hepáticas hipervasculares de hasta 5 mm Nódulo sólido renal izquierdo de 12 mm.
IMPRESIÓN: Condensación y atelectasia parcial del lóbulo inferior izquierdo. Pequeño foco de relleno alveolar lingular. Bocio nodular. Nódulo sólido renal izquierdo y lesiones focales hepáticas de naturaleza indeterminada.